Tomografía computada de tórax
Hallazgos: Árbol traqueo-bronquial principal permeable. No se observa focos de condensación ni nódulos pulmonares mayores de 5 mm. Banda parenquimatosa retráctil en el segmento apical del lóbulo superior derecho y opacidades reticulares subpleurales asociadas a bronquiolectasias en LSD y LM, compatibles con cambios post actínicos. Superficies pleurales y pericárdica sin alteraciones. Corazón de tamaño normal. Interrupción de vena cava inferior, con continuación del drenaje venoso a través del sistema ácigos - hemiácigos. Restantes grandes vasos del mediastino permeables y de calibre normal. Las venas hepáticas drenan directamente en conjunto en aurícula derecha. No se observa linfonodos mediastínicos ni hiliares aumentados de tamaño. Linfonodos axilares y retropectorales derechos aumentados de tamaño hasta 15 mm, con pérdida de su morfología normal y aumento de la densidad del tejido adiposo circundante. Esqueleto torácico sin lesiones infiltrativas ni traumáticas evidentes. Clips quirúrgicos en el tejido mamario derecho, lo que traduce cambios post quirúrgicos.
Impresión: Adenopatías axilares y retropectorales derechas.